TC DE TÓRAX
ANTECEDENTES CLÍNICOS: Disnea. Observación tromboembolismo pulmonar. Lupus eritematoso sistémico. Pulmón encogido. Se cuenta con serie de tomografías previas, las más reciente TC sin contraste de julio de 2017 y un Angiotac de tórax de enero de 2016.
DESCRIPCIÓN DE HALLAZGOS: Examen técnicamente adecuado, con buena opacificación de la arteria pulmonar y sus ramas. No se observan defectos de llene en el árbol arterial pulmonar compatibles con trombos. Tronco de la arteria pulmonar de 21 mm de diámetro. Cámaras cardiacas de tamaño conservado, con relación VD/VI < 1. Aorta torácica de calibre normal en todos sus segmentos. No se observan linfonodos mediastínicos aumentados de tamaño. Pequeño linfonodo paracardíaco derecho de 5 mm, inespecífico. Persisten las adenopatías axilares y retro pectorales derechas, aunque de menor tamaño, la mayor tamaño mide 12 mm (antes 16 mm). Superficies pleurales sin alteraciones. No se observa derrame pleural ni pericárdico. Discreto engrosamiento pericárdico liso de hasta 4 mm, sin calcificaciones ni cambios significativos respecto a estudio previo. Árbol traqueo-bronquial principal permeable. Escasas opacidades subpleurales en aspecto en el aspecto posterior de ambos lóbulos inferiores, posiblemente por hipoinsuflación. Finas bandas atelectásicas subsegmentarias basales izquierdas. No se observan nódulos de aspecto sospechoso. Esqueleto torácico sin lesiones traumáticas ni infiltrativas evidentes.
IMPRESIÓN: Examen sin evidencias de tromboembolismo pulmonar. Engrosamiento pericárdico, sin cambios. Adenopatías axilares y retropectorales derechas, de menor tamaño.